Hallazgos: Hemangioma intramuscular de pared abdominal resecado. Se cuenta con examen de marzo de 2019. Hallazgos. Vía aérea principal permeable. No se observa focos de condensación ni nódulos pulmonares de carácter sospechoso. Tampoco derrame pleural. Grandes vasos mediastínicos permeables y de calibre normal. Corazón de tamaño normal, no se observa derrame pericárdico. Linfonodos mediastínicos normales. Muy pequeños nódulos tiroideos hipodensos. Sin lesiones óseas de carácter destructivo.
Impresión diagnóstica: Pequeños nódulos tiroideos.